Hallazgos:
Examen técnicamente adecuado, con buena opacificación de la arteria pulmonar y sus ramas. No se observan defectos de llene en el árbol arterial pulmonar compatibles con trombos. Tronco de la arteria pulmonar de 28 mm de diámetro. Cámaras cardiacas de tamaño conservado, con relación VD/VI < 1. Ateromatosis cálcica de arterias coronarias. La arteria carótida comun izquierda se origina del tronco braquiocefálico derecho como variante anatómica. Ateromatosis cálcica de aorta torácica. Resto de grandes vasos mediastínicos sin alteraciones. No se identifican linfonodos mediastínicos aumentados de tamaño. No se observa derrame pleural. Pericardio sin alteraciones. Árbol traqueo-bronquial principal permeable. No se observan imágenes de condensación ni nódulos de aspecto sospechoso. Esqueleto torácico sin lesiones traumáticas ni infiltrativas evidentes. Tiroides aumentada difusamente de tamaño, heterogenea, con proyección de lóbulo izquierdo en situación intra-torácico.

Impresión:
Examen sin evidencias actuales de tromboembolismo pulmonar. Ateromatosis cálcica aorto-coronaria. Bocio intratorácico.